Hallazgos: Tráquea y bronquios principales de calibre conservado y permeables. Grandes vasos de trayecto y calibre normales. Pulmones adecuadamente insuflados, no se observan condensaciones. Nódulo de 4 mm en el segmento lateral del lóbulo medio. No se observa derrame pleural ni neumotórax. Corazón de tamaño normal. No se observan linfonodos mayores a 10 mm.
Impresión diagnóstica: Nódulo pulmonar derecho de naturaleza indeterminada.